TOMOGRAFÍA COMPUTADA DE TÓRAX
DESCRIPCIÓN DE HALLAZGOS: Se compara con TAC previo de junio 2010. Nódulo de 5 mm. de diámetro en el segmento medial del LM sin cambios . Nódulo de 8 mm en el LSD adyacente a un bronquio subsegmentario anterior, sin cambios. Nódulo periférico de 4 mm. en el segmento basal posterior del LID , sin cambios. Nódulo de 6 mm. en el segmento basal antero medial del LII, sin cambios. Nódulo de 5,8 mm. en el segmento basal antero medial del LII (media 4 mm en TC previa). Nódulo de 2 mm. en el segmento anterior del LSI, sin cambios. Nódulo de 3,5 mm en el segmento anterior del LSI (casi imperceptible en TC previa). Nódulo de 2,8 mm en el segmento superior del LII (casi imperceptible en TC previa) Nódulo de 12 mm de diámetro en el LID (en la bifurcación del bronquio del segmento basal posterior). En examen previo media 8,5 mm. Pequeño nódulo parcialmente calcificado en el segmento ápico posterior del LSI sin cambios con respecto a TAC previo. El árbol traqueo bronquial principal se observa permeable. Las estructuras vasculares y mediastínicas no presentan alteraciones, salgo algunas placas calcificadas en las paredes aórticas. Variante anatómica con emergencia de la arteria carótida primitiva izquierda desde el tronco arterial braquiocefálico derecho. No se observa linfonodos mediastínicos aumentados de tamaño. Cámaras cardíacas de tamaño normal. No se observa derrame pericárdico.
IMPRESIÓN DIAGNÓSTICA: Nódulos pulmonares bilaterales menores de 1 cm, compatibles con metástasis. Cuatro de ellos con discreto incremento de su tamaño.